Hallazgos: Árbol traqueo bronquial principal permeable. Pulmones adecuadamente insuflados, sin imágenes de condensación ni nódulos. Superficies pleurales y pericardio sin alteraciones. Corazón de tamaño normal. Grandes vasos mediastínicos de trayecto y calibre normal. Linfonodos mediastínicos de tamaño normal. Esqueleto torácico sin lesiones agresivas evidentes.
Impresión: Estudio torácico sin evidencia diseminación de primario conocido.